HALLAZGOS:
Árbol traqueo-bronquial principal permeable. Pulmones adecuadamente insuflados. No se observan imágenes de condensación ni nódulos. No se visualizan linfonodos mediastínicos aumentados de tamaño. Corazón de tamaño normal. Grandes vasos mediastínicos de trayecto y calibre normal. Superficies pleural y pericárdica sin alteraciones. Esqueleto torácico normal.

IMPRESIÓN:
Examen sin evidencias de diseminación de primario conocido.